Tomografía computada de tórax
Descripción de hallazgos: Artefacto de movimiento. Árbol tráqueo-bronquial principal permeable. Grandes vasos mediastínicos de trayecto y calibre normales. Focos de condensación bibasales, asociados a derrame pleural bilateral moderado, algo mayor a derecha. Linfonodos paraórticos derechos , infraclavicular izquierdo y axilares bilaterales, algunos de estos últimos de centro hipodenso, miden hasta 21 mm. Corazón de tamaño normal. Catéter yugular izquierdo con extreme insinuado en aurícula derecha. Sonda enteral con extremo infradiafragmático.
Impresión: Focos de condensación bibasales asociados a moderado derrame pleural bilateral. Adenopatías paraaórticas , infraclavicular y axilares.